Informe de TC de tórax

Descripción de hallazgos:
Árbol traqueo-bronquial principal permeable. Algunas bronquiectasias cilíndricas en segmentos basales posteriores de los lóbulos inferiores. Extenso foco de condensación del LSD, que compromete principalmente los segmentos anterior y posterior de dicho lóbulo, asociado a imágenes en vidrio esmerilado periféricas. No se identifica nódulos pulmonares sospechosos. Algunas atelectasias subsegmentarias en el LM, língula y segmentos basales de lóbulos inferiores. Leve enfisema paraseptal y centrolobulillar y algunas imágenes quísticas de hasta 11 mm en el segmento posterior del LSD, en la condensación antes descrita. Superficies pleurales y pericárdica sin alteraciones. Leve cantidad de líquido pericárdico. Corazón aumentado de tamaño, principalmente a expensas de las aurículas. Leve dilatación del tronco de la arteria pulmonar, mide 33 mm de diámetro. Resto de los grandes vasos mediastínicos de calibre normal, con leve elongación de los troncos supraaórticos. Escasas placas de ateroma calcificadas en el arco aórtico. No se observa linfonodos mediastínicos aumentados de tamaño. Esqueleto torácico sin lesiones traumáticas ni infiltrativas evidentes. Escoliosis dorsal de convexidad derecha, asociada a extensos cambios degenerativos discales y vertebrales dorsales multisegmentarios. Acentuados cambios degenerativos glenohumerales izquierdos.

Impresión:
Extenso foco de condensación en el LSD. Leve enfisema pulmonar. Cardiomegalia y leve dilatación del tronco de la arteria pulmonar. Leve derrame pericárdico. Ateromatosis aórtica. Escoliosis y espondilosis dorsal multisegmentaria.